Tomografía computada de tórax

Hallazgos:
Árbol traqueo-bronquial principal permeable, con secreciones traqueales. Tubo endotraqueal a 48 mm de la carina. Pulmones sin imágenes de condensación. No se observa nódulos pulmonares sospechosos. Atelectasias basales posteriores en lóbulos inferiores. Superficie pericárdica sin alteraciones. Derrame pleural laminar bilateral. Corazón de tamaño normal. Calcificaciones en arterias coronarias. Grandes vasos mediastínicos de trayecto y calibre normales. Placas de ateroma parcialmente calcificadas en arco aórtico y aorta descendente. No se observa linfonodos mediastínicos aumentados de tamaño. Linfonodos hiliares derechos de 5 mm. Esqueleto torácico sin lesiones destructivas ni infiltrativas evidentes. Sonda enteral con extremo en la cámara gástrica. Pequeño nódulo hipodenso tiroideo derecho. Catéter yugular derecho con extremo distal en vena cava superior.

Impresión diagnóstica:
Atelectasias basales. Derrame pleural laminar bilateral. Ateromatosis aortocoronaria.